TC de tórax

Hallazgos:
Árbol traqueo-bronquial principal permeable. Pulmones hipoinsuflados. En el segmento basal posterior izquierdo, se identifica un nódulo sólido, espiculado de 30 x 23 mm en sus ejes principales, con algunos nódulos de menor tamaño en su periferia mal delimitados de hasta 7 mm. Moderado derrame pleural derecho, de aspecto loculado. Atelectasia del segmento basal posterior derecho. Enfisema centrolobulillar, de predominio en lóbulos superiores, con bula en el lóbulo inferior derecho de 50 mm. Pericardio sin alteraciones. Corazón de tamaño normal. Pericardio sin alteraciones. Grandes vasos mediastínicos de trayecto y calibre normales. A nivel de las ramas segmentarias arteriales de la língula y del lóbulo inferior izquierdo, y aparentemente lóbulo medio, se observan un defecto de llene lineal parcial. Linfonodos mediastínicos aumentados en número, menores a 10 mm. Esqueleto torácico sin lesiones traumáticas ni infiltrativas evidentes. Incidentalmente se identifica en el cuerpo y cola del páncreas una masa solido quística, de aspecto neoplásico, que mide 42 x 55 mm en sus ejes principales, con aparente compromiso del tronco celiaco y arteria esplénica. Quistes renales bilaterales. Hernia hiatal.

Impresión diagnóstica:
Nódulos pulmonares izquierdos sugerentes de implante secundario. Defecto de llene lineal del lóbulo inferior izquierdo, lóbulo medio y língula, que puede corresponder a tromboembolismo crónico. Moderado derrame pleural derecho loculado. Enfisema centrolobulillar, con bula en el lóbulo inferior derecho. Masa de aspecto neoplásico del cuerpo y cola del páncreas. Se sugiere complementar estudio con tomografía computada de abdomen y pelvis con contraste. Hernia hiatal.